TC de tórax

Descripción de hallazgos:
Árbol traqueo-bronquial principal permeable. Extenso compromiso pulmonar bilateral tanto periférico como peribroncovascular, caracterizado por vidrio esmerilado y condensación, mayor hacia posterior y las bases. Superficies pleurales y pericardio sin alteraciones. Corazón de tamaño normal. Grandes vasos mediastínicos de trayecto y calibre normales. Adenopatías paratraqueal derecha y paraaórticas de hasta 15 mm. Esqueleto torácico sin lesiones de aspecto agresivo. En los segmentos visibles en abdomen se identifica disminución de la densidad hepática.

Impresión:
Extenso neumopatía multifocal con patrón altamente sugerente de COVID-19. Adenopatías mediastínicas inespecíficas. Esteatosis hepática.